Hallazgos:
Árbol traqueo-bronquial principal permeable. Leve enfisema paraseptal en ápices pulmonares y trazas de enfisema centroacinar. Atelectasia parcial de los lóbulos inferiores, mayor a izquierda, lo cual no permite evaluar los nódulos descritos en estudio previo. Derrame pleural bilateral moderado bilateral mayor a izquierda, no presente en estudio previo, con densidad de agua y sin signos de complicación. Corazón de tamaño normal, pericardio sin alteraciones. Calcificaciones en arterias coronarias Pequeño calibre de la vena cava superior de la desembocadura, tiene un diámetro tranverso de 3 mm. Calcificaciones parietales del arco aórtico. Trombosis de aspecto crónico de la vena yugular interna derecha asociado a estenosis de la vena cava superior, similar a estudio previo. No se observan adenopatías mediastínicas. Pequeños nódulos hipodensos tiroideos bilaterales. Espondilosis dorsal. Esqueleto torácico sin lesiones traumáticas ni infiltrativas evidentes.

Impresión:
Derrame pleural bilateral moderado, que determina atelectasia de lóbulos inferiores. Leve enfisema pulmonar. Nódulos tiroideos. Secuelas de trombosis de vena yugular interna derecha y estenosis de vena cava superior. Ateromatosis aortocoronaria.